TC de tórax

Hallazgos:
Tráquea y bronquios principales permeables. Leve enfisema caracterizado por pequeñas bulas sub pleurales en lóbulos superiores. Las imágenes en espiración, demuestran significativo atrapamiento aéreo, especialmente en lóbulo inferiores. Múltiples nódulos pulmonares bilaterales, de pequeño tamaño y distribución subpleural, el de mayor tamaño corresponde a un nódulo de 5 mm en el lóbulo inferior derecho (imagen 58). Moderada calcificación del arco , aorta descendente y arterias coronarias. Corazón de tamaño normal. No observo adenopatías mediastínica. Las imágenes de abdomen superior muestran imágenes sugerentes de quistes renales.

Impresión diagnóstica:
Leve enfisema, y signos de neumonia intersticial descamativa. La presencia de atrapamiento aéreo sugiere patología de la vía aérea asociada. Pequeños nódulos pulmonares de aspecto indeterminado. Ateromatosis de aorta y coronarias.